Tomografía computada de tórax

Descripción de hallazgos:
Árbol tráqueo-bronquial principal permeable. Grandes vasos mediastínicos de trayecto y calibre normal. Pulmones bien insuflados, sin sombras de condensación ni nódulos. No se observa derrame pleural. Linfonodos paracardiacos derechos aumentados de tamaño, el mayor de aproximadamente 17 mm. Corazón de tamaño normal. Estructura ósea sin alteraciones.

Impresión:
Adenopatias paracardíacas derechas.